Tomografía computada de tórax
Descripción de hallazgos: Árbol traqueo-bronquial principal permeable. Engrosamiento pleural izquierdo difuso, nodular y concéntrico, que se extiende a la pleura mediastínica y cisura mayor, con algunas calcificaciones irregulares en su espesor y discreto realce tras la administración del medio de contraste, determinando disminución importante del volumen pulmonar. Este engrosamiento presenta estrecha relación con aorta descendente y ventrículo izquierdo, sin identificar claramente un claro plano de clivaje entre ellos. Además rodea la arteria interlobar, arterias segmentarias del lóbulo superior y la vena pulmonar inferior. En el aspecto ínfero posterior muestra contenido hipodenso bien delimitado, que impresiona corresponder a derrame encapsulado de discreta cuantía, con espesor de 15 mm. No se observa compromiso categórico de los arcos costales. Pulmones sin focos de condensación evidentes, ni imágenes nodulares. En mediastino anterior se observa una imagen hipodensa, irregular, que mide 14 x 7 mm, que pudiese estar en el contexto de una adenopatía. Superficie pleural derecha sin alteraciones, sin signos de derrame. Corazón de tamaño normal. Grandes vasos mediastínicos de trayecto y calibre normales. Esqueleto torácico sin lesiones traumáticas ni infiltrativas evidentes. Dudoso engrosamiento de la pared posterior del aspecto superior del estómago, en este examen no dirigido y sin preparación adecuada.
Impresión diagnóstica: Engrosamiento nodular pleural izquierdo con las características descritas. Dentro de los posibles diagnósticos diferenciales considerar origen neoplásico como primera posibilidad. Se sugiere estudiar en forma dirigida. La falta de plano de clivaje con el ventrículo izquierdo podría corresponder a compromiso del pericardio. Pequeño derrame pleural izquierdo encapsulado. Posible adenopatía mediastínica.